INFORME DE TC DE TÓRAX
DESCRIPCIÓN DE HALLAZGOS: Examen técnicamente adecuado, con buena opacificación de la arteria pulmonar y sus ramas. Defectos de llene centrales en las arterias para los segmentos apical y posterior del lobulo superior derecho, medial del lóbulo medio y superior del lóbulo inferior derecho. Tronco de la arteria pulmonar levemente aumentado de calibre, mide 31 mm de diámetro. Cámaras cardiacas aumentadas de tamaño a derecha, con relación VD/VI>1, y rectificación del septo interventricular. Grandes vasos mediastínicos sin alteraciones. No se observan linfonodos mediastínicos aumentados de tamaño. Superficies pleurales y pericardio sin alteraciones. Árbol traqueo-bronquial principal permeable. Atelectasias subsegmentarias bibasales. Opacidades en vidrio esmerilado y nodulares centrolobulillares de distribución peribroncovascular bilateral, levemente mayor a izquierda. Esqueleto torácico sin lesiones.
IMPRESIÓN: Tromboembolismo pulmonar multisegmentario a derecha con signos de sobrecarga ventricular derecha según lo descrito. Opacidades en vidrio esmerilado y nódulos peribroncovasculares que impresionan en contexto inflamatorio- infeccioso. Se sugiere controlar.